Hallazgos: Vía aérea principal permeable. Opacidades de vidrio esmerilado y focos de condensación periféricos y peribroncovasculares bilaterales, algunos de morfología redondeada, que comprometen todos los lóbulos pulmonares, predominantemente los inferiores. Engrosamiento septal bilateral leve. No se observa derrame pleural ni neumotórax. Leve dilatación del tronco de la arteria pulmonar, mide 31 mm. Resto de los grandes vasos mediastínicos de calibre normal. Mínima ateromatosis de vasos supraaórticos. Corazón de tamaño normal. No se observa derrame pericárdico. No se identifican adenopatías. Esqueleto torácico sin lesiones traumáticas ni destructivas. Hígado aumentado de tamaño, con esteatosis difusa.
Impresión diagnóstica: Neumonía multifocal, con patrón altamente sugerente de COVID-19. Leve dilatación del tronco de la arteria pulmonar, inespecífico. Hepatomegalia leve, asociada a esteatosis.